Tomografía computada de tórax

Descripción de hallazgos:
Árbol traqueobronquial principal permeable. Se mantienen los micronódulos centrolobulillares con atenuación en vidrio esmerilado difusos bilaterales, con discreto predominio superior. Nódulo sólido de 5 mm en el lóbulo medio. Leve enfisema pulmonar paraseptal y trazas de enfisema centroacinar. No se identifican focos de condensación ni derrame pleural. Se mantienen algunas bandas atelectásicas en lóbulos inferiores, mayores a derecha y língula. No se observa neumotórax. Ha disminuido el derrame pericárdico, actualmente leve. Grandes vasos mediastínicos de calibre normal. El tronco de la arteria pulmonar mide 27 mm. Linfonodos mediastínicos e hiliares calcificadas de hasta 11 mm, sin cambios. No se observan lesiones óseas de aspecto agresivo.

Impresión diagnóstica:
Patrón micronodular pulmonar bilateral asociado a linfonodos mediastínicos e hiliares calcificados, sugerente de neumoconiosis. Derrame pericárdico leve, de menor cuantía. Leve enfisema pulmonar.